Informe de TC de tórax
Hallazgos: Aorta torácica de calibre y trayecto conservados en todos sus segmentos. No se identifica signos de hematoma intramural ni flaps de disección en aorta torácica. Tronco de la arteria pulmonar de 28 mm de diámetro. Corazón de tamaño normal. Pericardio sin alteraciones. Linfonodos mediastínicos de tamaño normal. No se observa derrame pleural . Árbol traqueo-bronquial principal permeable. Atelectasias bibasales subsegmentarias algo mayor a izquierda. No se identifica imágenes de condensación ni nódulos mayores de 6 mm. Esqueleto óseo visibles sin alteraciones.
Impresión: Examen sin hallazgos de significado patológico.